TOMOGRAFÍA COMPUTADA DE TÓRAX
HALLAZGOS: Vía aérea principal permeable. Tubo traqueal bien situado. Secreciones en el bronquio fuente derecho, no obstructivas. Persiste atelectasia casi completa de los lóbulos inferiores, mayor a izquierda. Se han agregado nuevos foco de condensación peribroncovasculares y periféricos en el segmento anterior del lóbulo superior derecho, persisten sin cambios significativos los focos de relleno alveolar y opacidades centrolobulillares del lóbulo superior izquierdo. Derrame pleural bilateral, a derecha a moderado y a izquierda leve, de similar cuantía, sin signos de loculación. Adenopatía de 11 mm paratraqueal inferior izquierda. Corazón con aumento de grosor de la pared del VI. No se observa derrame pericárdico. Placas de ateroma calcificadas y no calcificadas parietales aórticas. Sonda enteral avanzada a abdomen. En aspecto posterior del mediastino visceral, contactando el tercio superior del esófago, a la altura de la emergencia de troncos supraaórticos se observa una lesión redondeada con contenido líquido bien delimitada de aproximadamente 25 x 19 mm, de pared fina, sin alteraciones del tejido adiposo circundante. Se ha retirado el catéter central izquierdo. El resto del estudio no muestra variaciones significativas.
IMPRESIÓN: Nuevos focos de relleno alveolar en el lóbulo superior derecho. Lesión con contenido líquido retroesofágica superior, posiblemente divertículo esofágico. Adenopatía paratraqueal inferior izquierda. Resto sin variaciones significativas.